Tomografía computada de tórax
Hallazgos: Vía aérea principal permeable. No se observa condensaciones. Enfisema pulmonar de predominio paraseptal asociado a elemento de fibrosis subpleural en los lóbulos inferiores, estables. Han aparecido varias opacidades nodulares pequeñas periféricas bilaterales, de hasta 6 mm (imágenes 104, 180, 209, 245, 260). La opacidad focal del lóbulo superior derecho que se controla no presenta variaciones (imagen 98). No se observa derrame pleural. Superficie pleural lisa. Grandes vasos mediastínicos de calibre normal. Corazón de tamaño normal. No se observa adenopatías. Esqueleto torácico sin lesiones destructivas. Canastillos intersomáticos de columna cervical inferior.
Impresión diagnóstica: Enfisema y fibrosis pulmonar en relación a tabaco, estable. Aparición de pequeñas opacidades focales pulmonares bilaterales, de naturaleza indeterminada.